TC DE TÓRAX

HALLAZGOS:
Lobectomía inferior izquierda y resección de nódulo del lobulo superior izquierdo. Atelectasia subsegmentaria del lobulo superior izquierdo, en la zona de la resección del nódulo (se observan clips metálicos en la periferia de esta atelectasia). Nódulo con atenuación en vidrio esmerilado en este lóbulo, de aproximadamente 13 mm de diámetro. Nódulo con atenuación en vidrio esmerilado en el segmento apical del lobulo superior derecho, de 6 mm, sin cambios con respecto a examen previo. Pequeños nódulos centrolobulillares periféricos en el segmento anterior del lobulo superior derecho (estos ya eran visibles en examen previo y no presentan variaciones). Finas bandas atelectasicas en el lobulo inferior derecho. Linfonodos mediastínicos sin cambios con respecto a examen previo. En particular el linfonodo precarinal no presenta variacion en el eje menor (que es el más reproducible).